TC DE TÓRAX
HALLAZGOS: Árbol tráqueo-bronquial principal permeable. Grandes vasos mediastínicos de trayecto y calibre normal. Aorta con placas ateromatosas cálcica. Los focos de condensación del lóbulo medio han disminuido de tamaño. Presentan algunos bronquios dilatados. En el segmento lingular inferior, persiste banda cicatricial con dilatación bronquial de similares características. No se observa derrame pleural. No se observa linfonodos mediastínicos aumentados de tamaño. Corazón de tamaño normal. Se identifican al menos 3 imagen redondeadas hipodensas hepáticas, de hasta 38 mm, de aspecto quístico
IMPRESIÓN: Focos neumónicos del lóbulo medio en resolución. Banda cicatricial lingular inferior con dilatación bronquial, sin cambios significativos. Lesiones focales hepaticas de aspecto quístico, que pueden estudiarse dirigidamente con ecografia de abdomen.